TC de tórax

Antecedentes clínicos:
Insuficiencia aórtica y mitral severa. TV monomorfa sostenida recuperada.

Hallazgos:
Válvula aórtica tricúspide, de velos finos no calcificados, de movilidad normal. Los diámetros de la raíz aórtica son: Anillo: 35,1 x 28,8 mm. Área 809 mm². Perímetro del anillo: 10,4 cm. A nivel de la porción sinusal mide 42 mm. La altura del anillo a la coronaria izquierda es de 14,7 mm, a la CD 21,5 mm. A nivel de la unión seno tubular mide 31,7 mm. Aorta ascendente tubular alcanza 36,5 mm. En el eje ilio femoral derecho el diámetro mínimo es de 9,1 mm a nivel de la femoral común, sin áreas de estenosis, calcificación ni tortuosidad significativa. El diámetro mínimo en el eje ilio femoral izquierdo es de 10,5 mm en segmento femoral común, sin áreas de estenosis, calcificación ni tortuosidad significativa. Troncos supraaórticos permeables y de calibre conservado. No se observan calcificaciones en la pared aórtica. El nacimiento de arterias coronarias es normal. Corazón aumentado de tamaño a expensas de las cavidades izquierdas, particularmente el ventrículo. No se observan trombos intracavitarios. La arteria pulmonar aumentada de calibre mide 34 mm. En el territorio vascular pulmonar no se observan evidentes defectos de llene que sugieran trombos. Importante dilatación de arterias bronquiales miden hasta 6 mm. No se observan adenopatías hiliares o mediastínicas. Tráquea y bronquios permeables, de calibre normales. Focos de aumento atenuación en vidrio esmerilado de distribución central bilateral compatible con edema, menos destacado que en resonancia previa. Banda parenquimatosa aspecto residual la base derecha. No se observa derrame pleural. Estructura ósea sin lesiones destructivas o infiltrativas. Cambios degenerativos de columna.

Impresión diagnóstica:
Leve dilatación de la raíz aórtica. Cardiomegalia a expensas de cavidades izquierdas. Aumento de calibre de la arteria pulmonar que sugiere una hipertensión pulmonar. Dilatación de arterias bronquiales. Signos de edema pulmonar de menor magnitud que en estudio previo. Accesos vasculares ilíaco femorales de amplitud suficiente.